Hallazgos: Tráquea y bronquios de calibre normal, permeables. No se han agregado lesiones nodulares pulmonares ni áreas de condensación. Cambios de aspecto secuelar actínico del lóbulo medio y lóbulo superior derecho. No se ha agregado derrame pleural. Corazón de tamaño normal. Arteria pulmonar de calibre conservado. Aorta de calibre y trayecto normales. No se han agregado adenopatías mediastínicas ni axilares. Hiperplasia tímica, sin variación. Tiroides con pequeños nódulos hipodensos bilaterales. Focos escleróticos en las porciones anteriores vertebrales dorsolumbares inespecíficos. Secuelas quirúrgicas mamarias derechas. Nódulo con densidad de tejido adiposo intramuscular deltoideo derecho de 10 mm, posiblemente lipoma.
Impresión: Examen sin evidencias de compromiso metastásico por su enfermedad base. Nódulos tiroideos.